Tomografía computada de tórax

Hallazgos:
Árbol traqueo-bronquial principal permeables con algunas secreciones en la tráquea. Paredes bronquiales engrosadas en forma bilateral y difusa, con secreciones mucosas endoluminales y algunas bronquiolectasias en el lóbulo inferior derecho. Enfisema paraseptal y centrolobulillar de predominio en lóbulos superiores, con bulas de hasta 45 mm. No se observa focos de condensación ni nódulos sospechosos. No se observa derrame pleural. Corazón de tamaño normal. Pericardio sin alteraciones. Grandes vasos mediastínicos sin alteraciones. Calcificaciones parietales aórticas, coronarias y de troncos supraaórticos No se observa linfonodos mediastínicos aumentados de tamaño. Fracturas del sexto y séptimo arco costal anterior izquierdo, con signos de consolidación en evolución. Fracturas por aplastamiento de cuerpos vertebrales dorsales medios y lumbar superior.

Impresión:
Enfisema pulmonar. Ateromatosis aorto-coronaria. Fracturas vertebrales dorsolumbares y costales izquierdas.